TC DE TÓRAX

HALLAZGOS:
Examen técnicamente adecuado, con buena opacificación de la arteria pulmonar y sus ramas. No se observan defectos de llene en el árbol arterial pulmonar compatibles con trombos. Tronco de la arteria pulmonar de 28 mm de diámetro. Corazón aumentado tamaño, relación VD / VI <1, con aumento de tamaño de la aurícula izquierda. Prótesis valvular aórtica. Calcificación coronaria. Dilatación aneurismática de la aorta ascendente, mide 43 mm de diámetro. Calcificación severa del arco aórtico y moderada de segmento descendente aorta torácica y de vasos supraaórticos. Linfonodos mediastínicos de tamaño conservado. Árbol tráqueobronquial principal permeable. Leve engrosamiento septal de predominio bibasal, que puede reflejar signos de congestión. No se observa imágenes de condensación ni nódulos pulmonares mayores a 5 mm. Superficie pleural y pericardio sin alteraciones. Marcapasos en pared torácica superior izquierda, electrodo en la orejuela izquierda y la región apical del VD. Acuñamiento anterior del cuerpo vertebral de T11 y L1, sin cambios. Alambres de esternotomía continuos. Hígado cirrótico, con ascitis leve y circulación colateral. Prótesis biliar.

IMPRESIÓN DIAGNÓSTICA:
Examen sin evidencia de tromboembolismo pulmonar. Leve engrosamiento septal de predominio bibasal, que puede reflejar signos de congestión. Cardiomegalia. Dilatación de la aorta ascendente. Ateromatosis cálcica aórtica, coronaria y de vasos supraaórticos.